TC de tórax
Hallazgos: Se obtuvo adecuada representación y opacificación de la arteria pulmonar y sus ramas, sin observarse imágenes endoluminales sugerentes de trombosis. El tronco de la arteria pulmonar es de calibre normal y mide 19 mm. Árbol traqueobronquial y ramas principales permeables. Grandes vasos mediastínicos de trayecto y calibre habitual. Pulmones adecuadamente insuflados, sin imágenes de condensación evidentes. Pequeño quiste pulmonar de 6 mm en el segmento basal anteromedial del lóbulo inferior izquierdo. No se observa derrame pleural ni neumotórax. Corazón de tamaño normal, sin observarse derrame pericárdico. No se identifican linfonodos aumentados de tamaño mediastínicos.
Impresión: Examen negativo para TEP.